TC DE TÓRAX

HALLAZGOS:
Árbol traqueo-bronquial principal permeable. Pulmones adecuadamente insuflados, sin imágenes de condensación. Pequeño nódulo subpleural de 9 mm subsólido, con componente sólido de 5 mm, en el segmento superior del lóbulo inferior derecho (imagen 109). Nódulos calcificados pequeños derechos benignos. Superficies pleurales y pericardio sin alteraciones. Corazón de tamaño normal. Grandes vasos mediastínicos de trayecto y calibre normales. No se observa linfonodos mediastínicos aumentados de tamaño. Esqueleto torácico sin lesiones destructivas.

IMPRESIÓN:
Nódulo subsólido del lóbulo inferior derecho, de naturaleza indeterminada. Se sugiere controlar en tres a seis meses.